TC de tórax
Hallazgos: Árbol tráqueo-bronquial principal permeable, con secreción traqueal. En el origen del tronco arterial braquiocefálico se observa un flap de disección que se extiende aproximadamente por un centímetro, sin cambios respecto a estudio de 2012. Resto grandes vasos mediastínicos de trayecto y calibre normal. Placas de ateroma calcificadas parietales aórticas y coronarias. Pulmones bien insuflados, en LSI se observa una banda atelectásica asociada a disminución de volumen pulmonar, de aspecto residual. Nódulo de 4,5 mm en segmento superior del LID, sin cambios. Nódulos de base pleural con calcificaciones a niveles de los segmentos superiores de ambos lóbulo inferiores, sin cambios. No se observan otros nódulos mayores de 3 mm. No se observan imágenes de condensación. Leve derrame pleural izquierdo. No se observan linfonodos mediastínicos aumentados de tamaño. Corazón de tamaño normal.
Impresión: Pequeño flap de disección en origen de tronco arterial braquiocefálico, sin cambios. Nódulo pulmonar derecho de naturaleza indeterminada, sin cambios. Leve derrame pleural izquierdo. Ateromatosis cálcica de aorta y coronaria.